Informe de TC de tórax

Descripción de hallazgos:
Artefacto de movimiento que limita la evaluación adecuada de las bases pulmonares, en este contexto se observa: Vía aérea principal permeable. Leve enfisema centrolobulillar. No se identifican focos de condensación ni nódulos sospechosos de malignidad. Superficies pleurales y pericardio sin alteraciones. Corazón de tamaño normal. Grandes vasos mediastínicos de calibre y trayecto conservado, con placas ateromatosas mixtas en el arco aórtico, principales vasos supraaórticos y aorta descendente sin ulceraciones. No identifico adenopatías mediastínicas. Secuela de fractura del arco posterior de la novena costilla derecha.

Impresión:
Leve enfisema pulmonar. Ateromatosis aórtica y de los vasos supraaórticos. Secuela de fractura costal inferior derecha.